Tomografía computada de tórax
Descripción de hallazgos: Vía aérea central permeable. Engrosamiento difuso de las paredes bronquiales. Gruesa banda parenquimatosa retráctil apical derecha que coalesce en imagen pseudonodular parcialmente calcificada adyacente al bronquio lobar superior derecho que determina distorsión de la arquitectura pulmonar. Inmediatamente medial se observa varias adenopatías segmentarias, lobares e hiliares derechas con gruesas calcificaciones de tipo pop corn en su espesor. Opacidades reticulares bilaterales subpleurales sin predominio céfalo-caudal claro, asociado a escasas bronquiolectasias por tracción. Leve engrosamiento septal liso apical y bibasal. Trazas de enfisema centroacinar. Derrame pleural bilateral de leve cuantía, mayor a derecha y con componente cisural. No se observa derrame pericárdico. Dilatación de la aorta ascendente y del tronco de la arteria pulmonar cuyos diámetros miden 47 mm y 33 mm respectivamente. Ateromatosis aórtica y de troncos arteriales supraórticos. Corazón aumentado de tamaño, de predominio izquierdo. Calcificaciones coronarias. Válvulas protésicas en anillos aórtico y mitral. Adenopatías paratraqueal inferior y subcarinal de hasta 12 mm. Adenopatía prevascular de 8 mm. Linfonodo prominente de 3 mm en cadena mamaria interna derecha. Nódulo de densidad grasa de 43 mm en receso costofrénico derecho, que impresiona corresponder a mielolipoma suprarrenal derecho ascendido al tórax a través de una pequeña hernia de Bochdalek. Esqueleto torácico sin lesiones de aspecto agresivo. Cambios degenerativos multisegmentarios cérvico-dorsales. Leve anterolistesis C4. Alambres de esternotomía continuos.
Impresión diagnóstica: Dilatación atrio-ventricular izquierda, asociada a congestión pulmonar y leve derrame pleural bilateral, mayor a derecha. Signos de enfermedad pulmonar difusa fibrosante, con patrón indeterminado para UIP. Cambios fibrocicatriciales en LSD asociados a adenopatías calcificadas lobares e hiliares ipsilaterales, posiblemente en contexto de secuelas de TBC. Adenopatías mediastínicas, inespecíficas. Dilatación de la aorta ascendente y del tronco de la arteria pulmonar. Ateromatosis aortocoronaria y supraórtica. Mielolipoma suprarrenal derecho ascendido al tórax.